Tomografía computada de tórax

Hallazgos:
Vía aérea principal permeable. Bronquiectasias aisladas en el lóbulo inferior derecho. Nódulo sólido de de 10 mm en el segmento superior del lóbulo inferior derecho, de contornos bien delimitados y, homogénea y sin calcificaciones. Nódulo sólido redondeado de 6 mm en el segmento superior del lóbulo inferior izquierdo (imagen 154). Nódulos poligonales con aspecto de linfonodos bilaterales. Bandas atelectásicas bibasales mayores a derecha y en lóbulo medio. Mínima cantidad de líquido pleural izquierdo. Corazón de tamaño levemente aumentado. Disminución de la densidad sanguínea que sugiere algún grado de anemia. Ateromatosis coronaria. Dilatación del tronco de la arteria pulmonar, mide 40 mm de diámetro. Aorta de calibre y trayecto habitual, con ateromatosis calcificada. Linfonodos mediastínicos prominentes, no mayores de 10 mm. Adenopatías pericardiofrénicas, la mayor de 10 mm en el eje menor Esqueleto torácico sin lesiones agresivas. Espondilosis y osteocondrosis dorsal. Bloque vertebral en T11-T12. Nodularidad de la superficie hepática que sugiere un daño hepático crónico. Esplenomegalia.

Impresión diagnóstica:
Bronquiectasias en el lóbulo inferior derecho. Nódulos pulmonares de naturaleza indeterminada. Adenopatías pericardiofrénicas, inespecíficas. Ateromatosis aortocoronaria. Dilatación del tronco de la arteria pulmonar, que puede traducir hipertensión pulmonar.